Informe de TC de tórax

Hallazgos:
Vía aérea principal permeable. Ha disminuido significativamente el compromiso alveolar bilateral, persistiendo tenues opacidades en vidrio esmerilado de predominio central y mayores en los lóbulos inferiores. También persisten las imágenes quísticas pulmonares bilaterales sin cambios. Leve enfisema centrolobulillar en lóbulos superiores. No se observa derrame pleural ni neumotórax. Grandes vasos mediastínicos de calibre normal. Corazón de tamaño normal. Importante disminución de tamaño de las adenopatías mediastinicas previamente descritas, persistiendo algunos linfonodos levemente aumentados de tamaño en los hilios y regiones axilares.

Impresión:
Compromiso pulmonar difuso caracterizado por opacidades en vidrio esmerilado en disminución y quistes pulmonares. Considerar entre las posibilidades diagnósticas proceso linfoproliferativo. Disminución de tamaño de las adenopatías previamente descritas.